Informe de TC de tórax
Hallazgos: Examen técnicamente bien realizado, con adecuada opacidad de la arteria pulmonar y de sus ramas. No se observan defectos de llene sugerentes de tromboembolismo pulmonar en el árbol arterial pulmonar. Cavidades cardíacas de tamaño normal, con relación VD/VI menor a 1. Calcificaciones en vasos coronarios. Cambios postquirúrgicos de revascularización miocárdica. Grandes vasos mediastínicos de calibre normal. El tronco de la arteria pulmonar mide 28 mm. Árbol traqueo-bronquial principal permeable. No se observan imágenes de condensación ni nódulos pulmonares de aspecto sospechoso. Pulmones poco insuflados, con bandas atelectásicas bibasales algo mayores que en examen previo. No se observa derrame pleural ni pericárdico. Resto del examen sin cambios.
Impresión: Examen negativo para tromboembolismo pulmonar. Atelectasias subsegmentarias bibasales.